Tomografía computada de tórax
Hallazgos: Árbol traqueobronquial principal permeable. Parénquima pulmonar sin focos de condensación. Imágenes micronodulares bilaterales dispersas, muy posiblemente impactaciones mucosas. Leve enfisema paraseptal en ambos ápices. Superficies pleurales lisas. No se observa derrame pleural. Corazón de tamaño normal. Grandes vasos del mediastino de calibre normal, permeables. Placas de ateroma en la pared aórtica y territorio coronario izquierdo. Linfonodos mediastínicos de tamaño normal. Esqueleto torácico sin lesiones traumáticas ni destructivas. Osificación del ligamento longitudinal anterior, lateralizada a derecha, en los segmentos comprendidos entre T3 y T11.
Impresión: Examen sin evidencias de diseminación torácica. Leve enfisema paraseptal.